TC de tórax
Descripción de hallazgos: Vía aérea principal permeable. Focos de condensación que comprometen gran parte del pulmón izquierdo. Leve derrame pleural bilateral. Enfisema pulmonar paraseptal y centrolobulillar leve. No se identifica nódulos sospechosos. Aumento de calibre del tronco de la arteria pulmonar hasta 37 mm. Dilatación de la aorta ascendente hasta 42 mm. Placas de ateroma calcificadas parietales aórticas y en los troncos supraaórticos. Arteria subclavia derecha aberrante, como variante anatómica. Corazón levemente aumentado de tamaño. Calcificaciones en arterias coronarias. No se observa derrame pericárdico. Algunos linfonodos mediastínicos menores de 10 mm. Nódulo hipodenso en el polo superior del riñón derecho de 62 mm, de aspecto quístico. Catéter yugular derecho con extremo distal en vena cava superior. Esqueleto torácico sin lesiones destructivas.
Impresión diagnóstica: Neumonía multilobar izquierda. Leve derrame pleural bilateral. Leve enfisema pulmonar. Aumento de calibre de la arteria pulmonar, que puede traducir hipertensión pulmonar. Dilatación de aorta ascendente. Ateromatosis aortocoronaria.